INFORME DE TC DE TÓRAX

HALLAZGOS:
Examen con artefacto de movimiento, el cual degrada la calidad de la imagen. Árbol traqueo-bronquial principal permeable. Imagen redondeada con contenido aéreo, de 22 mm, a nivel paratraqueal derecho a la altura de las clavículas, que puede corresponder a traqueocele. Pulmones hipoinsuflados, sin imágenes de condensación ni nódulos. Superficies pleurales y pericardio sin alteraciones. Corazón aumentado de tamaño. Calcificaciones a nivel del plano valvular aórtico. Grandes vasos mediastínicos de trayecto y calibre normales. Ateromatosis cálcica aórtica, de arterias coronarias y de troncos arteriales supraaórticos. No se observan linfonodos mediastínicos aumentados de tamaño. Pequeña hernia hiatal por deslizamiento. Aerobilia. Esqueleto torácico sin lesiones.

IMPRESIÓN:
Examen limitado por artefacto de movimiento. No se observa evidencias de diseminación macroscópica intratorácica de enfermedad de base. Cardiomegalia. Ateromatosis cálcica aórtica, de arterias coronarias y de troncos arteriales supraaórticos. Aerobilia.